TC de tórax
Hallazgos: Examen técnicamente adecuado, con buena opacificación de la arteria pulmonar y sus ramas. No se observan defectos de llene en el árbol arterial pulmonar compatibles con trombos. Tronco de la arteria pulmonar de 24 mm de diámetro. Cámaras cardíacas de tamaño conservado, con relación VD/VI < 1. Grandes vasos mediastínicos sin alteraciones. Calcificaciones parietales de la aorta. No se observan linfonodos mediastínicos aumentados de tamaño. Derrame pleural bilateral leve asociado a atelectasia de los segmentos basales de ambos lóbulos inferiores. Mínima cantidad de líquido pericárdico. Engrosamiento del intersticio periférico de predominio a nivel de lóbulos superiores. No se observan nódulos pulmonares mayores a 3 mm. Árbol traqueo-bronquial principal permeable. Esqueleto torácico sin lesiones.
Impresión: Examen sin evidencias de tromboembolismo pulmonar. Derrame pleural bilateral leve asociado a atelectasia de los segmentos basales de ambos lóbulos inferiores. Engrosamiento del intersticio periférico de predominio a nivel de lóbulos superiores como signo sugerente de edema pulmonar.